Tomografía computada de tórax

Hallazgos:
Se obtiene contraste adecuado de la arteria pulmonar y sus ramas. Tronco de la arteria pulmonar de calibre normal. No se observa defecto de llene sugerente de trombos. Aorta de trayecto y calibre normales. Calcificaciones parietales aórticas. Acentuado ascenso de la cúpula diafragmática derecha, con atelectasia compresiva del parénquima pulmonar adyacente. Imágenes de enfisema paraseptal en ambos lobulos inferiores.

Impresión:
Sin evidencias de tromboembolía pulmonar. Ascenso diafragmático derecho y fenómenos de atelectasia compresiva en el parénquima pulmonar adyacente.